Tomografía computada de tórax
Hallazgos: Vía aérea principal permeable. Extenso vidrio esmerilado bilateral de predominio periférico en todos los lóbulos pulmonares, mayor en los lóbulos superiores, en la regiones basales de ambos pulmones aparecen focos de condensación también periféricos y algunas imágenes parenquimatosas en banda. Quiste aéreo de pared fina de 21 mm en el segmento basal anteromedial del lóbulo inferior izquierdo, inespecífico. No se observa derrame pleural. Grandes vasos mediastínicos de calibre normal. Calcificaciones parietales aórticas. Corazón de tamaño normal, no se observa derrame pericárdico. Calcificaciones en arterias coronarias. Linfonodos paratraqueales inferiores bilaterales aumentados de tamaño hasta 13 mm. Sin lesiones óseas de aspecto agresivo.
Impresión: Hallazgos altamente sugerentes de neumonía por Covid19. Ateromatosis aortocoronaria. Adenopatías mediastínicas.